Hallazgos: No se observan defectos de llene hasta las ramas segmentarias principales de la arteria pulmonar que sugieran corresponder a trombos. Tronco de la arteria pulmonar mide 21 mm de diámetro. Corazón de tamaño normal. Relación VD/VI < 1. Árbol traqueo-bronquial principal permeable. Condensación con componente atelectásico del lóbulo inferior izquierdo e imágenes de relleno alveolar de segmentos basales posteriores derechos. Opacidades centrolobulillares en vidrio esmerilado en lóbulo superior derecho. Adenopatías paratraqueales izquierdas y en ventana aortopulmonar de hasta 12 mm. Prótesis valvular aórtica.Aorta ascendente dilatada, mide 45mm. Calcificaciones parietales aórticas y de arterias coronarias. No se observa derrame pleural ni pericárdico. Vesícula biliar con cálculo calcificado de 10 mm.
Impresión: Examen sin evidencia de tromboembolismo pulmonar. Condensación con componente atelectásico del lóbulo inferior izquierdo. Focos de condensación en LID y opacidades centrolobulillares en LID que pueden tener origen infeccioso. Adenopatías mediastínicas. Ateromatosis aórtica y de arterias coronarias. Colelitiasis.